Hallazgos: Examen técnicamente adecuado, con buena opacificación de la arteria pulmonar y sus ramas. No se observan defectos de llene en el árbol arterial pulmonar compatibles con trombos. Tronco de la arteria pulmonar de 37 mm de diámetro. Cardiomegalia, con relación VD/VI < 1. Aurícula derecha dilatada de hasta 72 mm en cuatro cámaras. Dilatación de la raíz aórtica que alcanza los 42 mm de diámetro. No se observan linfonodos mediastínicos aumentados de tamaño. Superficies pleurales y pericardio sin alteraciones. Árbol traqueo-bronquial principal permeable. Pulmones adecuadamente insuflados, sin imágenes de condensación ni nódulos sospechosos mayores de 5 mm. Hemangioma del cuerpo vertebral de D7. Nódulos tiroideos bilaterales de hasta 8 mm. Ateromatosis cálcica coronaria.
Impresión diagnóstica: Examen sin evidencias de tromboembolismo pulmonar. Dilatación del tronco de la arteria pulmonar, que puede estar en contexto de hipertensión pulmonar. Cardiomegalia, con mayor dilatación de aurícula derecha. Posible dilatación aneurismática de la raíz aórtica. Nódulos tiroideos bilaterales, Hemangioma del cuerpo vertebral de D7.